Descripción de hallazgos:
Vía aérea principal permeable. No se observan focos de condensación. Disminución de volumen del pulmón izquierdo, especialmente de lóbulo inferior. En la base izquierda se observan formaciones nodulares contiguas, de base pleural, de 2.5, 3.6 y 4.6 cm en el plano axial, con densidad de hasta 30 UH. Nódulo sólido de 15 mm en el vértice del pulmón izquierdo. Imágenes de aspecto residual en ambos lóbulos superiores, a izquierda con algunas calcificaciones. Engrosamiento y leve derrame pleural izquierdo, de predominio en el lóbulo inferior, asociado a tenues calcificaciones lineales. Grandes vasos mediastínicos de trayecto y calibre conservados, con placas de ateromas parietales aórticas. Adenopatía subaórtica de 10 mm. Linfonodo paratraqueal inferior derecho de 10 mm, parcialmente calcificado. Corazón aumentado de tamaño, con electrodo de marcapasos en ventrículo derecho. Pequeña hernia diafragmática posterior derecha., con contenido adiposo.

Impresión:
Nódulos sólidos pulmonares izquierdos. Engrosamiento y leve derrame pleural izquierdo de aspecto residual. Cardiomegalia. Ateromatosis cálcica aórtica. Pequeña hernia diafragmática posterior derecha.